TC de tórax

Hallazgos:
Árbol tráqueo-bronquial principal permeable. Grandes vasos mediastínicos de trayecto normal. Ateromatosis de botón aortico y arterias coronarias. La aorta ascendente mide 41 mm y la descendente 30 mm. El tronco de la arteria pulmonar principal mide 27 mm. Persiste el patrón difuso bilateral en vidrio esmerilado periférico asociado a un infiltrado reticular, bronquiolectasias por tracción y nódulos centrolobulillares. También persiste el mosaico de perfusión en ambas bases. Los numerosos nódulos pulmonares sólidos bilaterales se mantienen estables en número y tamaño. Los de mayor tamaño de 12 mm en el segmento anterior del LSD y en el segmento anterior del LSI de 6 mm. El resto varía entre 2 y 5 mm. No se observa derrame pleural. Linfonodos mediastínicos menores de 10 mm. Corazón de tamaño normal, sin derrame pericárdico. Angiomiolipoma renal izquierdo de 18 mm. Nódulo de 39 mm en relación al fondo gástrico, contactando con el polo superior del riñón, sin cambios.

Impresión diagnóstica:
Enfermedad pulmonar difusa con elementos de fibrosis, de patrón no UIP, sin cambios significativos respecto a control anterior. Nódulos pulmonares de naturaleza indeterminada. Ateromatosis aórtica y coronaria. Leve dilatación aórtica.